TC de tórax

Hallazgos:
Árbol traqueo bronquial principal permeable. En el parénquima pulmonar persisten las imágenes cicatriciales en el lóbulo superior izquierdo sin variación, no se observa nódulos ni masas pulmonares. En el mediastino no hay adenopatías, la aorta y la arteria pulmonar tiene calibre normal, hay finas calcificaciones en el arco aórtico. Reservorio de quimioterapia en pared torácica superior izquierda, extremo distal del catéter en vena cava superior. No observo derrame pleural, ni pericárdico.

Impresión:
Sin evidencias de compromiso intratorácico por su enfermedad de base.